Informe de TC de tórax
Descripción de hallazgos: Examen técnicamente adecuado, con buena opacificación de la arteria pulmonar y sus ramas. No se observan defectos de llene en el árbol arterial pulmonar compatibles con trombos. Tronco de la arteria pulmonar de 20 mm de diámetro. Cámaras cardíacas de tamaño conservado, con relación VD/VI < 1 Grandes vasos mediastínicos sin alteraciones. No se observan linfonodos mediastínicos aumentado de tamaño. Superficies pleurales y pericardio sin alteraciones. Árbol traqueo-bronquial principal permeable. No se identifican imágenes de condensación ni nódulos pulmonares sospechosos. Esqueleto torácico sin lesiones de aspecto agresivo.
Impresión: Examen sin evidencia de tromboembolismo pulmonar.